Tomografía computada de tórax

Descripción de hallazgos:
Se logra adecuado contraste a nivel de arteria pulmonar y ramas segmentarias. Defecto de llene central compatible con trombo a nivel del aspecto distal de la rama derecha de la arteria pulmonar, con extensión a la arteria del lóbulo superior derecho, la que se extiende hacia sus ramas segmentarias; y de la arteria interlobar, con compromiso de las ramas del lóbulo medio y del lóbulo inferior derecho. Se observa además trombo a nivel de la arteria del lóbulo inferior izquierdo que se extiende hacia sus segmentos superiores y basales. Arteria pulmonar a nivel de la bifurcación mide 34mm. Corazón de tamaño normal.Tabique interventricular recto.Relación VD/VI es mayor a 1. Árbol tráqueo-bronquial principal permeable. Grandes vasos mediastínicos de trayecto y calibre normal. Pequeñas condensaciones subsegmentarias periféricas en base pulmonar izquierda. No se observa derrame pleural. No se observa linfonodos mediastínicos aumentados de tamaño.

Impresión diagnóstica:
Tromboembolismo pulmonar asociado a signos de hipertensión pulmonar y sobrecarga ventricular derecha. Pequeños focos de condensación subsegmentaria periférica basal izquierda.